TC de tórax

Hallazgos:
Árbol traqueo-bronquial principal permeable. Imágenes micronodulares centrolobulillares mal definidas en el segmento anterior de lóbulo superior derecho, asociados a una atelectasia subsegmentaria. Banda atelectásica subsegmentaria basal izquierda. No se observa focos de condensación ni nódulos sospechosos. Opacidad nodular focal parcialmente calcificada de 8 mm en el segmento superior del lóbulo inferior derecho, inespecífica (Imagen 166). No se observa derrame pleural ni pericárdico. Corazón de tamaño normal. Calcificaciones coronarias. Grandes vasos mediastínicos de tamaño y calibre normal. Placas de ateroma calcificadas en aorta ascendente. No se observa linfonodos mediastínicos aumentados de tamaño. Esqueleto torácico sin lesiones traumáticas ni destructivas.

Impresión:
Signos de bronquiolitis en lóbulo superior derecho. Ateromatosis aortocoronaria.